DESCRIPCIÓN DE HALLAZGOS: Tráquea, bronquios centrales permeables. Derrame pleural bilateral moderado, con un espesor aproximado de 5 cm a derecha y 6 cm a izquierda, sin realce evidente de las hojas pleurales. Determina atelectasia pasiva de los lóbulos inferiores bilaterales. Opacidad en vidrio esmerilado asociado a bronquiectasias agrupadas en racimo a nivel del segmento medial del lóbulo medio. Leve enfisema pulmonar de lóbulos superiores. Edema generalizado del tejido celular subcutáneo y adiposo mediastínico. No hay adenopatías mediastínicas supra claviculares ni axilares.
IMPRESIÓN: Edema generalizado. La lesión descrita a nivel del lóbulo medio plantea con mayor probabilidad un foco inflamatorio. Derrame pleural bilaterales.